TC DE TÓRAX

HALLAZGOS:
Árbol traqueo bronquial principal permeable. Tubo traqueal situado a 4 cm de la carina. Opacidades de relleno alveolar periféricas bibasales y signos de disminución de volumen pulmonar. No se observa derrame pleural ni neumotórax. Grandes vasos mediastínicos de calibre y trayecto normales. Catéter venoso central yugular derecho con su extremo distal insinuado en la aurícula derecha. Corazón de tamaño normal. No se observan linfonodos mediastínicos aumentados de tamaño. Sonda enteral avanzada hasta abdomen.

IMPRESIÓN:
Focos de relleno alveolar y atelectasia bibasal.